HALLAZGOS:
Se obtiene adecuada opacificación de grandes vasos mediastínicos. Tronco de la arteria pulmonar levemente aumentado de tamaño, mide 3.2 cm. Árbol traqueo bronquial principal permeable. Se observa atelectasia de los segmentos basales posterior y lateral de ambos lóbulos inferiores, asociado a moderado derrame pleural bilateral, no se demuestra realce de las hojas pleurales. Se observan múltiples adenopatías supraclaviculares, mediastínicas, hiliares bilaterales y paraaórticas, las de mayor tamaño miden hasta 2.4 cm., ubicadas en el hilio izquierdo y paratraqueal derecha. No se observa confluencia ni abscedacion nodal. Corazón de tamaño normal. No se observa derrame pericárdico.

IMPRESIÓN:
Múltiples adenopatías mediastínicas e hiliares bilaterales, mas probablemente en contexto de trastorno linfoproliferativo, el diagnostico diferencial incluye a la sarcoidosis. Derrame pleural moderado bilateral, asociado a atelectasia de los segmentos posterior y lateral de ambos lóbulos inferiores.